Informe de TC de tórax
Hallazgos: Nódulo pulmonar sólido de bordes espiculados con retracción de la pleura adyacente en el segmento medial del lóbulo medio de 15 mm de diámetro (157). Dos nódulos pulmonares sólidos en el segmento apical del lóbulo superior derecho de 6 mm (67) y de 3 mm en el (imagen 78). Nódulo subpleural del segmento basal anterior del lóbulo inferior derecho de 6 mm, otra opacidad nodular subpleural también en el mismo segmento de 8,5 mm (imagen 207). Pequeño nódulo de 4 mm en el segmento anterior del lóbulo superior izquierdo (74) con centro hipodenso y otro nódulo de 2 mm en el segmento basal posterior del lóbulo inferior derecho (187). No se observa imágenes de condensación ni derrame pleural. Árbol traqueo-bronquial principal permeable. Imagen nodular de 7 mm parietal anterolateral derecha en la tráquea, inespecífica, podría corresponder a secreciones. No se identifica adenopatías mediastínicas ni hiliares. Grandes vasos mediastínicos de trayecto calibre normal. Ateromatosis cálcica del arco aórtico y aorta descendente. Pequeño quiste aéreo subpleural de 10 mm en el lóbulo inferior izquierdo, inespecífico. Corazón de tamaño normal. sin lesiones en arterias coronarias. No se identifica lesiones óseas traumáticas ni destructivas en el esqueleto torácico. Foco de enostosis en el segundo arco costal derecho. Osteocondrosis y disminución de altura de algunos cuerpos vertebrales de la columna dorsal. Hernia hiatal por deslizamiento. Nódulo suprarrenal izquierdo con densidad 7 UH, con características de adenoma. Calcificación puntiforme en el plano dermo-epidérmico de la región submentoniana.
Impresión: Nódulo sólido en el lóbulo medio, de aspecto neoplásico. Pequeños nódulos pulmonares bilaterales de naturaleza indeterminada. Ateromatosis aortocoronaria. Hernia hiatal. Nódulo suprarrenal izquierdo, con características de adenoma.